TC de tórax
Descripción de hallazgos: Tráquea con cambios post resección parcial infracricoidea y anastomosis término-terminal. Se asocia a edema de la fascia cervical superficial, plano muscular y tejido celular subcutáneo adyacentes, hiporrealce tiroideo en el istmo y parte del lóbulo derecho, junto con mínimo enfisema. Hacia distal la vía aérea se encuentra permeable y de calibre normal, con discreto engrosamiento parietal traqueal y secreciones en los bronquios principal izquierdo e intermedio. Tubo traqueal a 36 mm de la carina. Estabilidad del compromiso pulmonar intersticial bilateral difuso caracterizado por opacidades reticulares, opacidades en vidrio esmerilado y pequeños focos de condensación de distribución peribroncovascular y subpleural. Disminución de tamaño de la imagen tubular en el lóbulo inferior izquierdo compatible con neumatocele, mide 14 mm (antes 23 mm). No se observa derrame pleural ni pericárdico. Corazón de tamaño normal. Ateromatosis coronaria. Menor dilatación del tronco de la arteria pulmonar, mide 30 mm, asociado a similar discreta dilatación de sus ramas en los lóbulos superiores e inferiores. Restantes grandes vasos mediastínicos de calibre normal, permeables. No se identifican linfonodos mayores de 10 mm. No se observa aparición de lesiones óseas de aspecto agresivo. Catéter venoso central izquierdo de inserción periférica con extremo distal en vena cava superior, sin cambios. Se ha avanzado la sonda gástrica, actualmente con extremo distal en el cuerpo.
Impresión: Cambios post resección traqueal parcial sin signos sugerentes de complicación. Estabilidad del compromiso pulmonar intersticial difuso, inespecífico. Puede ser secundaria a enfermedad intersticial de base o estar en el contexto infeccioso/post infeccioso. Imagen tubular en el lóbulo inferior izquierdo de menor tamaño. Menor dilatación del tronco de la arteria pulmonar. Resto del estudio sin cambios.